HALLAZGOS: Tráquea y bronquios principales permeables y de calibre conservado. Pulmones adecuadamente insuflados, sin focos de condensación. Nódulo de 3 mm en el segmento ápico-posterior del lóbulo superior izquierdo. No se observa derrame pleural. Grandes vasos mediastínicos de trayecto y calibre normales. Nodulo hipodensa tiroideo izquierda de 2,8 cm, que se extiende al mediastino superior. No se observan linfonodos mediastínicos aumentados de tamaño. Corazón de tamaño normal.
IMPRESIÓN: Nódulo pulmonar izquierdo de naturaleza indeterminada. Nodulo tiroideo izquierda con extensión a mediastino superior.